Informe de TC de tórax

Hallazgos:
Árbol traqueo bronquial principal permeable. Nódulo de 4 mm en segmento medial del lóbulo medio (imagen 174). Atelectasia subsegmentaria lingular inferior. Pequeños nódulos calcificados, sin cambios. No se observa focos de condensación ni derrame pleural. Grandes vasos mediastínicos permeables y de calibre conservado. Aorta con placas de ateroma calcificadas, destacando una placa polipoidea en el arco distal que mide aproximadamente 7 mm, sin cambios. Corazón de tamaño normal. Esqueleto torácico sin signos lesiones traumáticas ni destructivas evidentes. Reservorio subcutáneo pectoral derecho con catéter con extremo distal en aurícula derecha.

Impresión:
Nódulo pulmonar de naturaleza indeterminada, el que ha permanecido estable. Ateromatosis aórtica, con placa polipoidea en el arco distal.